Tomografía computada de tórax

Hallazgos:
Árbol traqueo-bronquial principal permeable. No se observa imágenes de condensación. Banda atelectásica lingular inferior. Pequeñas opacidades centrolobulillares en vidrio esmerilado en lóbulos superiores. Nódulo de 3 mm en el lóbulo superior derecho (imagen 45). Superficies pleurales y pericardio sin alteraciones. Corazón de tamaño normal. Calcificación parcial del anillo valvular mitral. Arterias carótidas comunes elongadas. Resto de grandes vasos mediastínicos de trayecto y calibre normales. Ateromatosis cálcica de arco aórtico, aorta descendente y de vasos supraorticos. No se observan linfonodos mediastínicos aumentados de tamaño. Esqueleto torácico sin lesiones traumáticas ni infiltrativas evidentes. Glándula tiroides con calcificación en lóbulo izquierdo. Hernias diafragmáticas posteriores con contenido adiposo.

Impresión diagnóstica:
Opacidades centrolobulillares sugerente de bronquiolitis celular. Pequeño nódulo pulmonar indeterminado. Ateromatosis cálcica aortica y de vasos suprarticos.